Descripción de hallazgos:
Examen técnicamente adecuado, con buena opacificación de la arteria pulmonar y sus ramas. No se observan defectos de llene en el árbol arterial pulmonar compatibles con trombos. Tronco de la arteria pulmonar de 23 mm de diámetro, normal. Cámaras cardiacas de tamaño conservado, con relación VD/VI < 1. Grandes vasos mediastínicos de calibre y trayecto normales. Linfonodos hiliares izquierdos y mediastínicos aumentados de tamaño, de hasta 11 mm en el grupo subcarinal. Moderado derrame pleural izquierdo, con signos de loculación, asociado a un discreto engrosamiento y realce del pleural. No se identifica derrame pleural derecho. Superficie pericárdica sin alteraciones. Árbol traqueo-bronquial principal permeable. No se identifican focos de condensación ni nódulos pulmonares de carácter sospechoso. Opacidades en vidrio esmerilado y engrosamiento septal liso asociado a atelectasias pasivas subsegmentarias en el lóbulo superior e inferior izquierdos. Esqueleto torácico sin lesiones traumáticas ni infiltrativas evidentes.

Impresión diagnóstica:
Examen sin evidencias de tromboembolismo pulmonar. Moderado derrame pleural izquierdo con signos de loculación. Adenopatías hiliares izquierdas y mediastínicas.